Descripción de hallazgos:
Árbol traqueo-bronquial principal permeable. Atelectasia de segmentos basales del lóbulo inferior derecho, de morfología algo redondeada. Bandas parenquimatosas basales izquierdas en el lóbulo medio. Derrame pleural moderado a derecha, con realce de las hojas pleurales, sin signos de organización. Derrame pleural laminar izquierdo. No se observa derrame pericárdico. Corazón de tamaño normal. Ateromatosis coronaria. Grandes vasos mediastínicos de trayecto y calibre normales. Placas de ateroma hipodensas en el arco aórtico y aorta descendente. Adenopatías paracardíacas derechas de hasta 8 mm y en cadena mamaria interna derecha de hasta 5 mm. Esqueleto torácico sin lesiones traumáticas ni infiltrativas. Dilatación de la vía biliar extrahepática y quistes renales bilaterales.

Impresión:
Derrame pleural moderado a derecha, con caracteres de exudado. Leve derrame pleural izquierdo. Atelectasia de segmentos basales del lóbulo inferior derecho. Pequeñas adenopatías paracardíacas y mamarias internas derechas. Ateromatosis aortocoronaria.